TC de tórax

Hallazgos:
Árbol traqueo-bronquial principal permeable. Focos de condensación el lóbulo superior derecho, rodeado de vidrio esmerilado, sin evidencias de cavitación. No se identifican nódulos sospechosos. Leve enfisema centrolobulillar y paraseptal de predominio en lóbulos superiores. Superficies pleurales y pericardio sin alteraciones. Corazón de tamaño normal. Grandes vasos mediastínicos de trayecto y calibre conservados. Tenues placas ateromatosas parcialmente calcificadas en arco aórtico. Adenopatía paratraqueal derecha de 13 mm. Esqueleto torácico sin lesiones traumáticas ni infiltrativas evidentes.

Impresión:
Focos de condensación en el LSD, de aspecto infeccioso. Leve enfisema pulmonar. Ateromatosis aortica.